Descripción de hallazgos: Se identifican numerosos nódulos pulmonares de distintos tamaños, los mayores de aproximadamente 12 mm. Engrosamiento micronodular del intersticio subpleural en ambos pulmones, asociado a algunas imágenes de septos interlobulillares engrosados (particularmente en la base derecha). Ascenso de la cupula frenica izquierda, con condensación del parénquima pulmonar adyacente, posiblemente por atelectasia pasiva. Las estructuras vasculares mediastínicas no presentan alteraciones, salvo algunas placas cálcicas en las paredes aórticas. Adenopatias paraesofágicas superiores de aproximadamente 15 x 8 mm y 14 x 9 mm. Linfonodos paratraqueales menores de 10 mm en el eje menor. Acúmulo de secreciones a nivel de la carina. Cámaras cardíacas de tamaño normal. No se observa derrame pleural. No se observa derrame pericárdico. Numerosas lesiones líticas costales . algunas asociadas a fractura. La de mayor tamaño se ubica en el arco anterior de séptima costilla izquierda. Numerosas lesiones líticas en cuerpos vertebrales dorsales. Lesión lítica del arco posterior de la séptima vértebra dorsal, con componente de partes blandas que invade parcialmente el canal medular.
Impresión diagnóstica: Imágenes compatibles con metástasis pulmonares de diseminación hematógena y linfática. Metástasis óseas. Adenopatías mediastínicas paraesofágicas superiores.